Tomografía computada de tórax

Hallazgos:
Tráquea y bronquios de calibre normal, permeables. No se observa áreas de condensación. Nódulo con calcificación central de 6 mm en lóbulo inferior izquierdo, sin cambios. Persiste leve engrosamiento intersticial periférico el piso, de predominio en lóbulos superiores. No se ha agregado derrame pleural. Corazón de tamaño conservado, de grosor de la pared del VI. a expensa de cavidades izquierdas. Foco hipodenso septoapical parietal en el VI, de aspecto secuelar isquémico. Calcificación valvular aórtica. Calcificaciones y stents de arterias coronarias. Aorta de calibre normal, con múltiples placas de ateroma calcificadas en las paredes. Arteria pulmonar de calibre normal de 27mm. No se identifica adenopatías mediastínicas ni axilares. No se identifica lesiones óseas.

Impresión diagnóstica:
Engrosamiento intersticial periférico pulmonar bilateral, que puede corresponder a edema pulmonar. Entre los diagnósticos diferenciales considerar infección viral. Ateromatosis aortocoronaria. Hipertrofia ventricular izquierda y secuela isquémica en VI. Resto sin variaciones significativas respecto del control previo.